TC de tórax
Hallazgos: Árbol tráqueo-bronquial principal permeable. Grandes vasos mediastínicos de trayecto y calibre normal. Placas calcificadas en el arco aórtico, origen de los troncos supra-aorticos y coronarias. El tronco de la arteria pulmonar medido a nivel de la bifurcación esta en el limite alto de lo normal (29 cm) Pulmones bien insuflados, sin imágenes de condensación. Pequeños granulomas calcificados. Nódulo en el segmento basal posterior del LII, de 3 mm. No se observa derrame pleural. Linfonodos mediastínicos de tamaño normal.. Corazón de tamaño normal.
Impresión diagnóstica: Nódulo pulmonar izquierdo de naturaleza indeterminada. Ateromatosis cálcica de la aorta y coronarias